Informe de TC de tórax

Hallazgos:
Árbol traqueo-bronquial principal permeable. Signos de lobectomía superior izquierda. No se observa imágenes de condensación. Nódulo en segmento anterior de lóbulo superior derecho de 4 mm (imagen 165), sin cambios. Nódulo paracisural derecho de 4 mm, sin variación. No han aparecido otros nódulos. Opacidades lineales pleuropulmonares en el segmento basal anterior del lóbulo inferior izquierdo, de aspecto residual. Clips quirúrgicos en hilio izquierdo. Leve derrame pericárdico, presente en examen previo. Corazón de tamaño normal. Grandes vasos mediastínicos de calibre y trayecto normales. No se observa linfonodos mediastínicos aumentados de tamaño. Espondilosis dorsal. Sin lesiones traumáticas ni infiltrativas. Reservorio de quimioterapia sobre el pectoral mayor derecho, con extremo en vena cava superior.

Impresión:
Pequeños nódulos pulmonares derechos sin cambios. Leve derrame pericárdico.